Tomografía computada de tórax
Hallazgos: Examen técnicamente adecuado, con suficiente contraste a nivel del tronco de arteria pulmonar. No se observan defectos de clínica sugerentes de trombos en el tronco de la arteria pulmonar ni en sus principales ramas. Grandes vasos mediastínicos de calibre y trayecto conservado. El tronco de la arteria pulmonar mide hasta 24 mm. Ateromatosis aórtica y coronaria. Corazón de tamaño normal. Relación VD/VI menor a 1. No se observa derrame pleural ni pericárdico. No se observan linfonodos mediastínicos mayores de 10 mm de diámetro menor. Árbol traqueobronquial principal permeable. En el segmento posterior de lóbulo superior derecho se observan múltiples imágenes quísticas adyacentes a la pleura. No se observa foco de condensación ni nódulos pulmonares mayores de 4 mm de diámetro menor. Porciones visibles del esqueleto sin lesiones traumáticas ni destructivas evidentes. Porciones visibles del hígado de bordes nodulares con prominencia del lóbulo caudado, reflejando signos de daño hepático crónico.
Impresión: Examen sin evidencia de tromboembolismo pulmonar. Bronquiectasias en lóbulo superior derecho. Ateromatosis aortica y coronaria. Signos de daño hepático crónico.